Hallazgos: Adecuada opacificación del tronco de la arteria pulmonar y sus ramas. No se observan defectos de llenado sugerentes de trombos hasta ramas segmentarias. El tronco de la arteria pulmonar es de calibre normal. Grandes vasos mediastínicos permeables, de configuración habitual. Corazón de tamaño normal, relación VD/VI menor a 1. No se observan adenopatías mediastínicas, derrame pericárdico ni derrame pleural. Opacidades en vidrio esmerilado subsegmentarias basales bilaterales, con leve disminución de volumen, inespecíficas. Podrían ser de origen hiopventilatorio.
Impresión: Examen sin evidencia de TEP.